Hallazgos: Reservorio de quimioterapia en pared torácica anterior derecha, catéter subclavio con extremo distal en vena cava superior. Árbol tráqueo-bronquial principal permeable. Grandes vasos mediastínicos de trayecto y calibre normales, con algunas placas calcicas parietales en aorta descendente. Imagen sólido - quística, bien delimitada en contacto con la superficie pleural en segmento apicoposterior del lóbulo superior izquierdo de aprox. 52 x 27 x 37 mm, sin cambios significativos en comparación a examen previo. Infiltrados reticulares y opacidades en vidrio esmerilado bibasales asociadas a bronquiectasias y bronquiolectasias por tracción, sin cambios. Nódulos de 4 y 6 mm. en los segmentos anterior del LSD y apiposterior del LSI, sin variación significativa en comparación a examen previo.. No se observa derrame pleural ni neumotórax. Linfonodo subcarinal de 10 mm. Corazón de tamaño normal.
Impresión: Imagen sólido-quística en lóbulo superior izquierdo, compatible con implante secundario, sin variación significativa en comparación a examen previo. Signos de enfermedad pulmonar intersticial, sin cambios. Nódulo pulmonar derecho de aspecto indeterminado.